Hallazgos: Arbol traqueobronquial permeable. Condensación en segmento basal posterior y lateral del lóbulo inferior derecho. Condensación asociada probablemente a atelectasia en segmento posterior del lóbulo inferior izquierdo. Engrosamiento peribroncovascular de predominio en los tercios inferiores de ambos pulmones. Las condensaciones descritas se encuentran en zonas donde previamente se había descrito las bandas atelectásicas. No se observan nódulos pulmonares mayores de 3 mm. No se observa derrame pleural. Grandes vasos mediastínicos de calibre normal. Calcificaciones aórticas parietales. Corazón de tamaño normal. Calcificaciones en el anillo de la válvula mitral. Pericardio sin alteraciones. Linfonodo pretraqueal superior derecho de 4 mm de diámetro en su eje menor. Adenopatía paravertebral izquierda de 7 mm. Aorta elongada. Linfonodo en ventana pulmonar de 4 mm de diámetro menor. Signos de aplastamiento vertebrales múltiples. Suturas esternales sin evidencias de fractura.
Impresión: Condensaciones en los segmentos basales de ambos lóbulos inferiores. Ateromatosis cálcica aórtica. Signos de aplastamiento vertebral dorsal.